TOMOGRAFÍA COMPUTADA DE TÓRAX

DESCRIPCIÓN DE HALLAZGOS:
Examen técnicamente adecuado, con buena opacificación de la arteria pulmonar y sus ramas. Se observa un defecto de llene excéntrico de la rama para el lóbulo inferior izquierdo con extensión hacia rama segmentaria anteromedial ipsilateral, compatible con trombo. Tronco de la arteria pulmonar de 36 mm de diámetro. Cámaras cardiacas derechas levemente aumentadas de tamaño, con relación VD/VI igual a 1, sin desviación del septo interventricular. Se observa además leve reflujo de contraste hacia venas hepáticas. Aorta y vasos supraórticos de calibre normales, con placas de ateromatosis cálcicas parietales en arco aórtico y arterias coronarias. Adenopatías mediastínicas de 12 mm paratraqueal inferior, de 11 mm subcarinal, de 9 mm paraesofágica, aumentados de tamaño. Superficies pleurales y pericardio sin alteraciones. Traquea permeable. Pulmones adecuadamente insuflados, sin imágenes de condensación. Se observa vidrio esmerilado parcheado con patrón en mosaico de perfusión. Leve enfisema centrolobulillar. Engrosamiento septal de predominio apical. Nódulo calcificado, de 5 mm, adosado a la pleura en la base izquierda.

IMPRESIÓN DIAGNÓSTICA:
Tromboembolía pulmonar lobar inferior izquierda. Signos de hipertensión pulmonar y sobrecarga ventricular. Las opacidades en vidrio esmerilado descritas peden estar en contexto de hipertensión pulmonar o edema intersticial. Adenopatías mediastínicas. Ateromatosis aortocoronaria.